TC DE TÓRAX
HALLAZGOS: Tapón mucoso en el lóbulo inferior izquierdo. Atelectasia y condensación global del lóbulo inferior izquierdo. Bronquiectasias en el lóbulo superior derecho con impactación mucosa de algunas de ellas. En este lóbulo se observa también abundantes densidades centrolobulillares y algunos focos de condensación lobulillares. Bronquiectasias cilíndricas en el segmento superior del lóbulo inferior derecho, también con impactación mucosa de algunos de ellos. Pequeños focos de condensación en el segmento basal posterior del lóbulo inferior derecho, el cual también presenta algunas bronquiectasias. Tubo endotraqueal en posición adecuada. Línea venosa en vena cava superior. Neumomediastino disecando hacia los espacios extrapleurales de ambos hemitórax. Cámaras cardíacas de tamaño normal. Calcificaciones en paredes aórticas y en arterias coronarias. Sonda enteral avanzada hasta abdomen.